Informe de TC de tórax
Hallazgos: Árbol traqueo-bronquial principal permeable. No se observan imágenes de condensación. Pequeños nódulos calcificados menores a 3 mm, sin cambios. No se identifica nódulos sospechosos. Superficies pleurales y pericardio sin alteraciones. Corazón de tamaño normal. Tronco de arteria pulmonar aumentado de calibre, mide 33 mm. Ateromatosis aortica y de arteria subclavia izquierda. No se observan linfonodos mediastínicos aumentados de tamaño. Esqueleto torácico sin lesiones infiltrativas evidentes.
Impresión: Examen sin evidencias de diseminación torácica. Aumento de calibre de la arteria pulmonar. Ateromatosis aórtica.